Hallazgos:
Examen técnicamente adecuado, con buena opacificación de la arteria pulmonar y sus ramas. No se observa defectos de llene en el árbol arterial pulmonar compatibles con trombos. Tronco de la arteria pulmonar de 28 mm de diámetro. Cámaras cardiacas de tamaño conservado, con relación VD/VI < 1. Resolución de las adenopatía paratraqueal derecha y subcarinal previamente descritas. Linfonodos hiliares derechos de hasta 11 mm. Superficies pleurales y pericardio persisten sin alteraciones. Árbol traqueo-bronquial principal permeable. Tubo traqueal en posición baja, con extremo distal a 14 mm de la carina. Disminución de extensión de las opacidades en vidrio emerilado bilaterales. Pequeños focos de condensación subpleurales en las regiones posteriores de los lóbulos superiores. Aparición de consolidaciones-atelectasias de los segmentos basales de los lóbulos inferiores. Leve engrosamiento septal liso de predominio apical bilateral, pudiera ser congestivo. Leve enfisema pulmonar paraseptal. Esqueleto torácico sin lesiones agresivas. Dispositivo de marcapasos bicameral ubicado en la región pectoral izquierda con extremo distal de los electrodos en orejuela derecha y tercio apical del VD, el cable ventricular presenta un loop en el lumen del VD. Catéter venoso central subclavio izquierdo del extremo distal en vena braquiocefálica ipsilateral, sin cambios. Sonda enteral con extremo distal infradiafragmático.

Impresión diagnóstica:
Examen sin evidencias de tromboembolismo pulmonar. Disminución de extensión de los focos en vidrio esmerilado. Consolidaciones-atelectasias de los segmentos basales de los lóbulos inferiores.